TC DE TÓRAX
HALLAZGOS: Cambios postquirúrgicos de revascularización miocárdica. LIMA - DA, Ao - circunfleja y Ao - CD, que muestran un flujo distal. Dos tubos de drenaje subxifoideos, con extremos distales en mediastino anterior. Alambres de esternotomía en línea media, continuos y electrodos de estimulación epipericárdicos. No se identifican colecciones en la pared anterior del tórax. Leve enfisema las partes blandas de la pared torácica anterior y región cervical. Aumento atenuación del tejido adiposo periaórtico en relación a la raíz, posiblemente en contexto postquirúrgico reciente. Además se identifica una pequeña colección en mediastino anterior con densidad hemática (60 UH) que mide 4,9 x 2,8 cm en sus ejes transversos principales y extensión cefalocaudal de 5,5 cm. Leve neumomediastino y pequeño neumotórax laminar izquierdo. No se identifica neumotórax en campo pulmonar derecho. Leve derrame pleural bilateral mayor a izquierda con densidad no hemática, que ha aumentado respecto a estudio previo. Pericardio sin derrame significativo. Aorta torácica de calibre conservado, con múltiples placas ateromatosas en su mayoría hipodensas, con algunas calcificaciones. En particular se identifica la presencia de al menos dos placas hipodensas ulceradas, con una de mayor tamaño en relación al aspecto caudal del arco aórtico y que asocia aumento de atenuación del tejido adiposo adyacente. Existe una segunda placa ulcerada en el segmento descendente, sin cambios periaórticos significativos. Se aprecia además una placa hipodensa polipoidea en el tercio medio de la aorta descendente, de aspecto vulnerable. Troncos vasculares supraaórticos permeables, con numerosas placas ateromatosas hipodensas. Árbol traqueobronquial principal permeable. Escasa secreción mucosa en el bronquio principal izquierdo. Tubo traqueal con extremo distal a 45 mm de la carina, bien posicionado. No se identifican focos de condensación. Atelectasia parcial del lóbulo inferior derecho, permaneciendo insuflado partes de los segmentos superior y basal anterior. Bandas atelectásicas en la base del campo pulmonar izquierdo. Engrosamiento septal liso bilateral de aspecto congestivo, mayor que en estudio previo. Tronco de la arteria pulmonar levemente dilatado, mide 32 mm. Catéter Swan Ganz, con extremo distal posicionado en la rama de la arteria pulmonar para lóbulo superior derecho, en situación anómala. Corazón de tamaño normal. Pequeña adenopatía paratraqueal inferior derecha de 11 mm y linfonodo paracardíaco derecho de 5 mm, inespecífico. Restantes linfonodos mediastínicos de tamaño conservado. Esqueleto torácico sin lesiones agresivas evidentes. Sonda enteral cursando por esófago torácico, con extremo distal infradiafragmático.
IMPRESIÓN: Cambios postquirúrgicos de revascularización miocárdica, con pequeña colección hemática mediastínica anterior, leve neumoperitoneo y leve hidroneumotórax izquierdo, como hallazgos esperables en contexto postquirúrgico reciente. Severa ateromatosis mixta aórtica y de troncos vasculares supraaórticos, identificando placas ulceradas y de aspecto vulnerable. Considerar controlar de estimarse necesario. Discreto aumento de derrame pleural bilateral, ambos de leve cuantía. En control actual se asocia atelectasia parcial lobar inferior derecha. Signos de congestión pulmonar, que han aumentado respecto estudio previo. Enfisema de partes blandas en contexto postquirúrgico. Catéter Swan Ganz en posición anómala (se avisa a unidad coronaria).